INFORME DE TC DE TÓRAX
HALLAZGOS: Árbol traqueo-bronquial principal permeable. Bandas pleuroparenquimatosas apicales, secuelares. Algunos pequeños focos en vidrio esmerilado en el lóbulo apical y ápico posterior. No se observan imágenes de condensación ni nódulos sospechosos. Bandas atelectásicas y signos de hipoinsuflación en ambas bases. Superficies pleurales y pericardio sin alteraciones. Corazón de tamaño normal. Calcificaciones de arteria coronaria izquierda. Grandes vasos mediastínicos de trayecto y calibre normales. Calcificaciones en el arco aórtico y aorta descendente. No se observan linfonodos mediastínicos aumentados de tamaño. Fracturas costales de la tercera, cuarta y quinta costillas izquierdas en su aspecto lateral, mínimamente desplazadas.
IMPRESIÓN: Fractura de la tercera, cuarta y quinta costilla izquierdas, mínimamente desplazadas. Signos de bronquiolitis respiratoria en lóbulos superiores. Atelectasias bibasales. Ateromatosis aórtica y de arteria coronaria izquierda.